Informe de TC de tórax
Hallazgos: Examen limitado por artefacto de movimiento respiratorio. Pulmones poco insuflados. No se identifican focos de condensación ni nódulos mayores a 6 mm. Bandas atelectásicas subsegmentarias basales izquierdas. No se observa derrame pleural ni pericárdico. Corazón de tamaño normal. Aorta elongada, con placas marginales de ateroma fibrolipídicas y cálcicas predominantemente en el cayado. placas cálcicas en porción visible de la carótida común izquierda y tronco arterial braquiocefálico. No se observan linfonodos aumentados de tamaño. Esqueleto torácico con cambios degenerativos.
Impresión diagnóstica: Ateromatosis mixta en arco aórtico y cálcica en vasos supraaórticos.